Tomografía computada de tórax
Hallazgos: Árbol traqueo-bronquial principal permeable. Pulmones bien insuflados, no se observan focos de condensación. Se observan focos de enfisema pulmonar centroacinar y paraseptal bilaterales, de predominio en lóbulos superiores, con algunas bulas subpleurales apicales bilaterales de hasta 2 cm y en el lóbulo medio de hasta 2 cm. Pequeños focos de atenuación en vidrio esmerilado apicales bilaterales. Nódulo pulmonar de 2 mm apical izquierdo. Nódulos pulmonares de 2,8, 3,4 y 5,8 cm ubicados en la periferia del segmento ápicoposterior izquierdo. Superficies pleurales y pericardio sin alteraciones. Corazón de tamaño normal. Grandes vasos mediastínicos de trayecto y calibre normales. Se observan algunas placas de ateroma calcificado en raiz aórtica y arco aórtico. Linfonodos mediastínicos de tamaño normal. Esqueleto torácico sin lesiones.
Impresión: Enfisema pulmonar centroacinar y paraseptal de predominio en lóbulos superiores. Asociado a presencia de bulas subpleurales apicales y en lóbulo medio. Nódulos pulmonares de naturaleza indeterminada. Pequeños focos de atenuación en vidrio esmerilado apicales bilaterales, inespecíficos. Ateromatosis cálcica aórtica.